Informe de TC de tórax

Hallazgos:
Examen técnicamente inadecuado por gran artefacto de movimiento, en estas condiciones no se aprecian imágenes sugerentes de tromboembolismo pulmonar. Tronco de la arteria pulmonar de 20 mm de diámetro. Cámaras cardiacas de tamaño conservado, con relación VD/VI < 1. Grandes vasos mediastínicos sin alteraciones. No se observan linfonodos mediastínicos aumentados de tamaño. Se observa gran derrame pleural derecho multiloculado, asociado a engrosamiento pleural y atelectasia del parénquima pulmonar adyacente. Se aprecia colección subfrenica derecha, descrita en TC de abdomen y pelvis contemporáneo. Parénquima pulmonar del hemitorax izquierdo, parcialmente evaluable debido a gran artefacto de movimiento, en estas condiciones no se observa condensaciones ni nódulos mayores a 3 mm. Pericardio sin alteraciones. Árbol traqueo-bronquial principal permeable. Pulmones adecuadamente insuflados, sin imágenes de condensación ni nódulos. Esqueleto torácico sin lesiones.

Impresión diagnóstica:
Examen limitado por artefacto de movimiento, en estas condiciones no hay evidencias de tromboembolismo pulmonar. Gran derrame pleural multiloculado derecho, asociado a colección subfrenica derecha.